TOMOGRAFÍA COMPUTADA DE TÓRAX
DESCRIPCIÓN DE HALLAZGOS: Arbol traqueobronquial principal permeable. Grandes vasos mediastínicos de trayecto y calibre conservado. Pulmones adecuadamente insuflados, sin imagen de condensación ni nódulos. No se observan linfonodos mediastínicos aumentados de tamaño. No se observa derrame pleural ni neumotórax. Corazón de tamaño normal. No se observa derrame pericárdico.
IMPRESIÓN: Examen sin hallazgos de significado patológico.